INFORME DE TC DE TÓRAX
HALLAZGOS: Árbol traqueo-bronquial principal permeable. No se observa focos de condensación ni nódulos sospechosos. Lesión con densidad líquida extrapulmonar apical derecha, sin cápsula ni nódulos, que impresiona comunicado con el agujero intervertebral derecho T1-T2, con remodelación ósea y leve ensanchamiento de éste, mide aproximadamente 37 x 32 x 36 mm, no se observa alteración del tejido circundante. No se observa derrame pleural. Corazón de tamaño normal. Superficie pericárdica sin alteraciones. Grandes vasos mediastínicos de trayecto calibre conservados. No se observa adenopatías mediastínicas. En el esqueleto torácico no se observan lesiones óseas traumáticas ni destructivas. Cambios postquirúrgicos en los planos cutáneo y subcutáneo de la pared anterior del tórax en la línea media, con aumento de grosor del plano dermo-epidérmico. No se definen nódulos ni colecciones líquidas.
IMPRESIÓN: Tumor hipovascular extrapulmonar apical derecho, que puede corresponder a un tumor de la vaina nerviosa. Puede ser de utilidad complementar estudio con RM.